Tomografía computada de tórax
Hallazgos: Tronco y ramas principales de arteria pulmonar de calibre normal. Defectos no oclusivos en rama para lóbulo inferior derecho y segmentarias, no observo ramas ocluida ni estenóticas. No hay adenopatías hiliares ni mediastínicas. Hernia hiatal por deslizamiento contiene fundus y cuerpo gástricos. No hay dilatación del VD, corazón de tamaño normal. Aorta torácica con ateroma leve no complicado del arco. No hay derrame pleural ni pericárdico. Vía aérea central permeable. Insuflación pulmonar adecuada, nódulo cisural derecho de 5 mm (imagen 117) con características de linfonodo típico. Como variante anatómica las venas pulmonares izquierdas drenan hacia colector común que se conecta a aurícula izquierda.
Impresión diagnóstica: Tromboembolismo pulmonar, no hay evidencia de sobrecarga del VD. Ateromatosis leve de aorta torácica. Hernia hiatal sin evidencia de complicación.